Tomografía computada de tórax

Hallazgos:
Árbol tráqueo-bronquial principal permeable. Contenido espumoso en traquea distal. El bronquio derecho se ha repermeabilizado. Grandes vasos mediastínicos de trayecto y calibre normal. Placas parietales extensas de ateroma calcificado en todos los segmentos aórticos, arteria subclavia y arterias coronarias. Pulmones bien insuflados, con atelectasias en ambos lóbulos inferiores asociado con derrame pleural bilateral, de predominio derecho y de mayor cuantía que examen anterior. Banda atelectasia lingular inferior. Neumotorax derecho laminar, en regresión casi completamente con reexpansión pulmonar en comparación con examen previo. No se observa linfonodos mediastínicos aumentados de tamaño. Corazón de tamaño normal. Enfisema de partes blandas de pared torácica derecha. Fracturas de arcos costales posteriores derecha a nivel de T8 a T12, con desplazamiento significativo de T9 y T10. Fracturas de arcos costales posteriores izquierdos T9, T10 y T11 sin desplazamiento significativo. Espondilosis dorsal, acuñamientos de cuerpos dorsales bajos con aspecto de fracturas flexocompresivas no recientes.

Impresión:
Moderado derrame pleural derecho que ha aumentado en relación a examen previo. Neumotorax derecho en regresión, con adecuada reexpansión pulmonar. Fracturas costales bilaterales. Enfisema subcutáneo de partes blandas en pared toracica derecha. Ateromatosis cálcica aórtica, subclavia y arterias coronarias.